TC de tórax

Hallazgos:
Tráquea y bronquios principales permeables. Contenido en porción declive de la tráquea, que puede corresponder a secreciones. No se observan focos de condensación ni nódulos mayores de 5 mm. Pequeño nódulo sólido de 3 mm (imagen 132) y opacidad nodular de 5 mm (imagen 122) en lóbulo superior derecho, inespecíficos. Algunos pequeños nódulos calcificados, benignos. Opacidades en banda bibasales de aspecto residual - cicatricial. . Opacidades lineales atelectásicas en lóbulo superior derecho, lóbulo medio, língula y bibasales. Corazón aumentado de tamaño. Calcificaciones en vasos coronarios y en plano valvular aórtico. No se observa derrame pericárdico significativo. No se observa derrame pleural. Grandes vasos mediastínicos de calibre y trayecto conservados. Placas ateromatosas calcificadas en aorta descendente y en arterias subclavias. Disminución de calibre del la vena yugular interna derecha y tronco venoso braquiocefálico derecho. Adenopatías en cadenas mamarias internas bilaterales. Linfonodo hiliar izquierdo calcificado. Lesiones osteolíticas, con componente de partes blandas en cuerpos de la 2ª y 8ª vértebras torácicas y en 2° arco costal anterior derecho, no visibles en tomografía computada previa. Fractura antigua en cuarto arco costal derecho. Ginecomastia bilateral, de aspecto nodular a derecha. Catéter de quimioterapia en región pectoral derecha, con extremo distal en vena cava superior.

Impresión:
Sin hallazgos sugerentes un compromiso infeccioso en el tórax. Pequeños nódulos pulmonares en lóbulo superior derecho, de aspecto indeterminado. Lesiones osteolíticas en cuerpos vertebrales torácicos y en segundo arco costal derecho, de aspecto metastásico. Cardiomegalia. Ateromatosis aortocoronaria y de vasos supraaórticos.